Informe de TC de tórax
Antecedentes: Obs neumonía. LES.
Hallazgos: Tráquea y bronquios permeables. Bronquiectasias cilíndricas basales de los lóbulos inferiores, más evidentes en el lóbulo inferior izquierdo y língula. Leve reticulado subpleural basal bilateral. Foco de condensación periférico en el segmento medial del lóbulo medio, de morfología nodular, que contacta ampliamente la superficie pleural, con broncograma aéreo, sin hallazgos sugerentes de compromiso de la pared. Esta condensación es homogénea sin uso de contraste y no presenta calcificaciones en su espesor. No se observan otros focos ni nódulos sospechosos. Superficies pleurales normales, sin derrame. Aorta torácica y tronco de la arteria pulmonar de calibre conservado. Linfonodos mediastínicos levemente aumentados de tamaño, el mayor de ellos subcarinal de 16 mm. Corazón de tamaño normal. Leve cantidad de líquido pericárdico. Glándula tiroides aumentada de volumen. No se observan adenopatías supraclaviculares y/o axilares. No se observan lesiones óseas.
Impresión: Bronquiectasias basales. Foco de condensación en el lóbulo medio que puede corresponder a neumonia. Dado su aspecto se sugiere controla hasta resolución. Adenopatías mediastínicas, posiblemente reactivas. Leve derrame pericárdico. Bocio.